Tomografía computada de tórax

Hallazgos:
Árbol traqueo bronquial principal permeable. Nódulo de 10 mm en segmento apico posterior del lóbulo superior izquierdo (medía 14 mm en control previo). Nódulo de 5 mm en la língula subpleural , sin cambios. Nódulo de 13 mm basal en el lóbulo inferior izquierdo, sin cambios. Nódulo poligonal de 6 mm en el segmento lingular inferior (posiblemente linfonodo intrapulmonar), sin variaciones. No observo aparición de nuevos nódulos pulmonares. Opacidades reticulares y disminución de volumen en lóbulo superior derecho, que probablemente correspondan a secuelas de neumonitis actínica, sin variaciones. Adenopatía paraórtica sin variaciones significativas. Presenta un centro hipodenso, posiblemente por necrosis central. Aumento de calibre del tronco de la arteria pulmonar, que alcanza 32 mm de diámetro, con permeabilidad de sus ramas principales y segmentarias. Aorta de calibre normal. Corazón de tamaño normal. No observo derrame ni calcificaciones en el pericardio. Reservorio de quimioterapia en pared torácica superior izquierda, en dirección a vena subclavia izquierda.

Impresión:
Nódulos pulmonares estables en tamaño, salvo el del segmento apicoposterior que ha disminuido a la mitad de su volumen. Signos de hipertensión pulmonar. Secuelas de neumonitis actínica en lóbulo superior derecho.